Tomografía computada de tórax
Hallazgos: Densidades reticulares intralobulillares de distribución cortical en ambos pulmones, con mayor compromiso en las bases, asociadas a algunas imágenes de panalización No se observa opacidades en vidrio esmerilado. Banda atelectasica periférica en el lobulo inferior derecho. Nódulo poligonal de 6 mm en el lóbulo superior derecho. Nódulo de 7 mm de diámetro en el segmento basal posterior del lóbulo inferior izquierdo. Tenue nodulo con atenuación en vidrio esmerilado en el lobulo superior izquierdo, de aproximadamente 5 mm de diámetro. Árbol traqueobronquial principal permeable. Placas calcificadas aórticas. Linfonodos mediastínicos aumentados de tamaño. El tronco de la arteria pulmonar se observa dilatado.
Impresión: Enfermedad pulmonar intersticial difusa con elementos de fibrosis. Puede corresponder a neumonia intersticial usual (UIP) o neumonia interstiicial no específica fibrosa (NSIP). Nódulos pulmonares de naturaleza indeterminada. El nodulo poligonal posiblemente corresponde a un linfonodo intrapulmonar. Dilatación de la arteria pulmonar posiblemente en el contexto de hipertensión pulmonar. Ateromatosis cálcica aórtica y coronaria.